TC de tórax

Descripción de hallazgos:
Arbol traqueo-bronquial principal permeable. Divertículo traqueal posterolateral izquierdo. No se observan focos de condensación. Ha aparecido derrame pleural de moderada cuantía a izquierda con fenómenos de atelectasia pasiva en el parénquima pulmonar adyacente y bandas atelectásicas subsegmentarias en el LII. No se observa derrame pericárdico. Grandes vasos de calibre y trayecto normales. No se observan linfonodos mediastínicos aumentados de tamaño. Calcificaciones parietales aórticas y en coronaria izquierda. Cambios degenerativos en columna dorsal. Acuñamiento de cuerpo vertebral de L2.

Impresión:
Derrame pleural moderado a izquierda. Ateromatosis aorto-coronaria. Acuñamiento vertebral de L2 sin cambios.